HALLAZGOS:
Se logra adecuado contraste a nivel de arteria pulmonar y ramas segmentarias. No se observan defectos de llene sugerentes de trombos. Arteria pulmonar a nivel de la bifurcación de calibre normal. Cámaras cardiacas de tamaño normal, sin desviación de septo y con relación VD/VI menor a 1. Árbol tráqueo-bronquial principal permeable. Grandes vasos mediastínicos de trayecto y calibre normal. Ateromatosis cálcica del cayado aórtico. Pulmones bien insuflados, sin imágenes de condensación ni nódulos. Como variante se observa lóbulo de la ácigos. No se observa derrame pleural. No se observa linfonodos mediastínicos aumentados de tamaño. Segmentos visibles del hígado sin alteraciones. Granulomas calcificados del bazo.

IMPRESIÓN DIAGNÓSTICA:
Examen negativo para tromboembolismo pulmonar. Ateromatosis cálcica del cayado aórtico.